Tomografía computada de tórax

Hallazgos:
Árbol traqueo bronquial principal permeable, oclusión de bronquio interlobar derecho, con atelectasia lobar inferior completa secundaria, la cual muestra contorno convexo en su porción más proximal, sugerente de una masa central con realce tras la inyección de contraste. Lóbulo medio disminuido de volumen. Se observa en relación a la masa estenosis significativa de ramas segmentarias del lóbulo inferior de la arteria pulmonar y de la vena pulmonar inferior derecha la cual no presenta flujo. No se demostró nódulos pulmonares. Enfisema pulmonar moderado a severo, de distribución preferente en lóbulos superiores. No observo neumotórax. Derrame pleural laminar en seno costofrénico derecho. Linfonodo subcarinal de 7 mm de diámetro menor. Arco y aorta descendente con ateromatosis mixta, que no estenosa significativamente el lumen. Tronco de la arteria pulmonar de calibre normal. Corazón de tamaño normal sin derrame pericárdico. No observo alteración de las glándulas suprarrenales.

Impresión:
Masa pulmonar central que compromete el bronquio interlobar derecho, atelectasia postobstructiva del lóbulo inferior derecho. Adenopatías subcarinales. Enfisema pulmonar.